Informe de TC de tórax
Hallazgos: Árbol traqueo-bronquial principal permeable. Pequeña banda densa parenquimatosa apical izquierda de aspecto cicatricial. Atelectasia cicatricial en el subsegmento posterior del LSI asociado a bronquiectasias cilíndricas. Pulmones sin imágenes de condensación ni nódulos sospechosos. Superficies pleurales y pericardio sin alteraciones. Corazón de tamaño normal. Grandes vasos mediastínicos de trayecto y calibre normales. Ateromatosis aortica y de vasos coronarios. No se observan linfonodos mediastínicos aumentados de tamaño. Tenue nódulo tiroideo derecho de 15 mm. Esqueleto torácico sin lesiones traumáticas ni infiltrativas. Cambios degenerativos multisegmentarios.
Impresión: Cicatriz parenquimatosa en el lóbulo superior izquierdo con bronquiectasias cilíndricas en el subsegmento posterior del LSI. Ateromatosis aorto - coronaria. Nódulo tiroideo derecho.